TC de tórax

Antecedentes clínicos de tos crónica. No tabáquica. Hallazgos. Tráquea y bronquios permeables. Leve dilatación bronquial cilíndrica los lóbulos inferiores. Nódulos sólidos pulmonares bilaterales de distribución aleatoria, de distintos tamaños, de hasta 5 mm, en número mayor a 20. No se identifican áreas de condensación. No hay evidencias de derrame pleural. Corazón de tamaño normal con calcificaciones en arterias coronarias. Arteria pulmonar de calibre normal. Aorta de calibre en normal, con ateromatosis calcificada en las paredes. No se identifica adenopatías en mediastino. Pequeña hernia del hiato por deslizamiento. No se identifica lesiones óseas. Calcificación puntiforme mamaria izquierda. Imágenes hipodensas en los senos renales, que pueden corresponder a quistes parapiélicos.

Impresión:
Múltiples nódulos pulmonares bilaterales, de naturaleza indeterminada. No es posible descartar que correspondan a implantes secundarios. Ateromatosis aortocoronaria. Pequeña hernia hiatal.